Informe de TC de tórax
Descripción de hallazgos: Tráquea y bronquios principales permeables. Atelectasias posteriores bilaterales de predominio basal. Pequeños nódulos pulmonares no mayores de 3 mm. No han aparecido nódulos de aspecto sospechoso. Corazón de tamaño normal. No se observa derrame pleural ni pericárdico significativos. No se observan adenopatías mediastínicas. Catéter venoso yugular derecho con extremo distal en vena cava superior.
Impresión diagnóstica: Atelectasias posteriores bilaterales.